TOMOGRAFÍA COMPUTADA DE TÓRAX

DESCRIPCIÓN DE HALLAZGOS:
Tráquea y bronquios principales permeables, de calibre normal. El nódulo del segmento apical del lóbulo inferior derecho de similar tamaño (127 ). Han aparecido áreas peribroncovasculares en vidrio esmerilado en el segmento superior del lóbulo inferior derecho. No se observan las opacidades en vidrio esmerilado del estudio previo. Trazas de enfisema centroacinar. Sin condensación, derrame pleural ni neumotórax. No se observa linfonodos mediastínicos mayores de 10 mm. Corazón de tamaño normal. Sin derrame pericárdico. Grandes vasos mediastínicos de trayecto y calibre normal. Esqueleto torácico sin lesiones infiltrativas ni traumáticas evidentes. Leve espondilosis de columna dorsal. Reservorio de quimioterapia en la región pectoral derecha, con extremo distal en vena cava superior.

IMPRESIÓN:
Nódulo pulmonar del lóbulo inferior derecho, sin cambios. Áreas en vidrio esmerilado en el lóbulo inferior derecho, probablemente de origen inflamatorio - infeccioso.